HALLAZGOS:
Examen técnicamente adecuado, con buena opacificación de la arteria pulmonar y sus ramas. No se observan defectos de llene en el árbol arterial pulmonar compatibles con trombos. Tronco de la arteria pulmonar de 33 mm de diámetro. Cámaras cardiacas de tamaño conservado, con relación VD/VI < 1. Grandes vasos mediastínicos sin alteraciones. Placas parietales calcificadas en aorta y vasos coronarios. No se observan linfonodos mediastínicos aumentados de tamaño. Superficies pleurales y pericardio sin alteraciones. Árbol traqueo-bronquial principal permeable. Pulmones adecuadamente insuflados. Múltiplesopacidades en vidrio derivado que compromete en todos los lóbulos pulmonares, de predominio periférico con algunas pequeñas áreas de condensación en las bases pulmonares, especialmente a derecha, con algunas áreas de vidrio esmerialdo que presentan signo del halo reverso y discreto engrosamiento septal con aspecto empedrado. Esqueleto torácico sin lesiones. Cambios degenerativos de la columna vertebral. Incidentalmente se identifica esteatosis hepática.

IMPRESIÓN:
Examen sin evidencias de tromboembolismo pulmonar. Hallazgos descritos son altamente sugerente de neumonía por covid-19. Dilatación del tronco arteria pulmonar. Ateromatosis aorto coronaria. Esteatosis hepática.